TOMOGRAFÍA COMPUTADA DE TÓRAX
HALLAZGOS: Examen técnicamente adecuado, con opacificación apropiada de la arteria pulmonar y sus ramas. No se observan defectos de llenado en la circulación arterial pulmonar compatibles con trombos. Tronco de la arteria pulmonar de 25 mm de diámetro. Cámaras cardiacas con aumento del ventrículo derecho, con relación VD/VI > 1. Aorta y vena cava superior de calibre normal. Mínima ateromatosis aórtica y coronaria. Árbol traqueo-bronquial principal permeable. Pulmones adecuadamente insuflados. Opacidades en vidrio esmerilado y bandas de aspecto residual en ambos pulmones, predominantes en lobulos superiores, de menor extensión y densidad en comparación con serie radiológica previa. Pequeña bula paramediastínica en LSD. Superficies pleurales y pericardio sin alteraciones. No se observan linfonodos mediastínicos aumentados de tamaño. Esqueleto torácico sin lesiones de aspecto agresivo. Disminución difusa de la densidad hepática, compatible con infiltración grasa. Lesión de aspecto quística renal izquierda de hasta 15 mm.
IMPRESIÓN DIAGNÓSTICA: Examen sin evidencias de tromboembolia pulmonar. Neumonía multifocal COVID-19 en vías regresión. Esteatosis hepática. Lesión de aspecto quístico renal izquierda.